Informe de TC de tórax
Hallazgos: Árbol traqueo-bronquial principal permeable, con engrosamiento moderado de las paredes bronquiales. No se observan imágenes de condensación ni nódulos. Enfisema paraseptal y centro-lobular hacia los ápices. Signos enfermedad intersticial caracterizado por retículo y aumento de atenuación en vidrio esmerilado de predominio periférico, con algunos bronquios dilatados escasos en las bases pulmonares. No se observa panalización. Pequeña condensación en el lóbulo inferior derecho. No hay evidencias de atrapamiento aéreo en los cortes en espiración Superficies pleurales y pericardio sin alteraciones. Corazón aumentado de tamaño. Grandes vasos mediastínicos de trayecto y calibre normales. Placas de ateromas calcificadas parietales en el arco aórtico y arterias coronarias. Adenopatías mediastínicas de hasta 23 mm en el eje menor. Esqueleto torácico sin lesiones infiltrativas.
Impresión diagnóstica: Signos inflamatorios bronquiales. Enfermedad pulmonar intersticial con patrón indeterminado. Plantea el diagnóstico diferencial entre UIP y NSIP. Una enfermedad pulmonar intersticial relacionada a tabaco parece menos probable. Adenopatías mediastínicas, posiblemente reactivas a su enfermedad intersticial. Se sugiere considerar estudio histológico.